Tomografía computada de tórax
Hallazgos: Árbol traqueo-bronquial principal permeable, con secreciones adheridas en sus paredes. Pulmones moderadamente insuflados, con múltiples nódulos sólidos bilaterales, de bordes espiculados de hasta 13mm. Densidades reticulares intralobulillares de distribución periféricas asociadas en algunas zonas a bronquiolectasias por tracción. Corazón de tamaño normal. Grandes vasos mediastínicos de trayecto y calibre normales. El tronco de la arteria pulmonar mide 20 mm. y la rama derecha muestra una leve dilatación que alcanza los 25mm. La aorta presenta placas ateromatosas parcialmente calcificadas con pequeñas úlceraciones marginales. No se observan linfonodos mediastínicos aumentados de tamaño. Numerosos nódulos tiroídeos hipovasculares de hasta 9mm. Esqueleto torácico sin lesiones.
Impresión diagnóstica: Nódulos pulmonares bilaterales compatibles con metástasis Enfermedad pulmonar difusa con elementos de fibrosis. Ateromatosis aórtica. Bocio multinodular